TOMOGRAFÍA COMPUTADA DE TÓRAX
HALLAZGOS: Arbol traqueobronquial permeable. No se observan imágenes de condensación, pequeña banda atelectásica subsegmentaria lingular. De los nódulos pulmonares descritos en estudio previo algunos han aumentado de tamaño, a modo de ejemplo nódulo en LII mide 6 mm versus 4 mm en estudio previo (imagen 104) en LSI, 5 mm versus 3 mm a estudio previo (imagen 60). Han aparecido nódulos nuevos en ambos campos a modo de ejemplo: Nódulo de 8 mm en LSD (imagen 71), nódulo de 5 mm LID (imagen 102). Superficies pleurales y pericardio sin alteraciones. Corazón de tamaño normal. Grandes vasos mediastínicos de trayecto normal. Calcificación parietal arco aórtico. El tronco de la arteria pulmonar mide 30 mm. Catéter de quimioterapia con extremo distal en vena cava superior. No se observan linfonodos aumentados de tamaño. En cuerpo vertebral T10 se observa lesión de 9 mm de tipo no agresivo con bordes escleróticos, sin cambios respecto a exámenes previo.
IMPRESIÓN: Nódulos pulmonares, los cuales han aumentado en número y tamaño respecto a examen previo. Signos de hipertensión pulmonar. Ateromatosis de la aorta.